Hallazgos: Se obtuvo buena representación del tronco y las ramas de la arteria pulmonar. No se observan defectos de llenado sugerentes de trombos. Calibre del tronco de la arteria pulmonar alcanza 2,5 cm. La relación entre el diámetro del ventrículo derecho y el ventrículo izquierdo es menor a 1. No se observa derrame pericárdico ni derrame pleural. Áreas de enfisema centro lobulillar en segmento apical del lóbulo superior derecho. Zonas de aumento de la densidad en vidrio esmerilado en relacion a segmento apical del lóbulo superior derecho, asociado a bronquiectasia cilíndrica del segmento posterior del lóbulo superior derecho. Linfonodos de hasta 10 mm paraaórticos y precarinales algunos de ellos con pequeñas calcificaciones. Nódulo de 7mm en segmento lingular.
Impresión: Examen negativo para TEP. Áreas de relleno alveolar y vidrio esmerilado en segmento apical del lóbulo superior derecho, asociado a bronquiectasia adyacente, que pudiesen corresponder a focos de hemorragia alveolar. Enfisema centro lobulillar apical derecho. Nódulo segmento singular.